Hallazgos: Vía aérea principal permeable. No se observan imágenes de condensación. Atelectasias subsegmentarias en lóbulo inferior derecho. Pequeños nódulos de 3 mm en el lóbulo superior derecho. No se observa derrame pleural ni neumotórax. Grandes vasos mediastínicos de trayecto y calibre conservados. Corazón de tamaño normal. leve cantidad de líquido pericárdico. Linfonodos mediastínicos menores de 10 mm. Linfonodos en ligamento gastrohepático de hasta 8 mm.
Impresión: Pequeños nódulos pulmonares derechos de naturaleza indeterminada.